TC de tórax

Hallazgos:
Árbol tráqueo-bronquial principal permeable. Grandes vasos mediastínicos de trayecto y calibre normal. Pulmones hipoinsuflados, con parénquima con atenuación en vidrio esmerilado difuso, que impresiona estar en el contexto de adquisición en espiración. No se observan focos de condensación. No se observa derrame pleural. Se observan algunas burbujas de aire pleural hacia el aspecto posterior y posteromedial del tercio superior del hemitórax derecho. No se observa linfonodos mediastínicos aumentados de tamaño. Corazón de tamaño no evaluable debido a hipoventilación. Fractura de rasgo transverso del tercio medio de la clavícula izquierda con fragmento distal desplazado hacia anterior. Fracturas costales, no desplazadas, comprometiendo aspectos anteriores de segundo, quinto y sextos arcos costales izquierdos y sexto y octavo arcos costales derechos.

Impresión:
Fractura levemente desplazada del tercio medio de la clavícula izquierda y de arcos costales segundo, quinto y sextos izquierdos y sexto y octavo derechos. Las áreas de vidrio esmerilado asociado a hipoinsuflación, pueden ser secundarios a hipoventilación pulmonar, sin evidenciar categóricamente signos de contusión ni hemorragia parenquimatosa, correlacionar con antecedentes. Mínimo neumotórax derecho (de muy escasa cuantía).